Tomografía computada de tórax
Hallazgos: Árbol traqueo bronquial principal permeable. La tráquea presenta aumento relativo del diámetro antero posterior, que da un aspecto de tráquea en “vaina de sable”. Opacidad pulmonar bien delimitada de 2.5 cm en la periferia del segmento anterior del lóbulo superior izquierdo, de base pleural. Nódulo de 10 mm en el segmento basal lateral del lóbulo inferior izquierdo. Areas periféricas de relleno alveolar posteriores de ambos lóbulos superiores. Enfisema pulmonar moderado a severo, de distribución centro-lobulillar y predominio en lóbulos superiores. Derrame pleural bilateral de moderada cuantía. Arteria pulmonar de calibre normal, hay un defecto de llene asociado a dilatación de la rama basal posterior para el lóbulo inferior derecho, compatible con trombo agudo. Aorta torácica de calibre conservado,presenta leve dilatación fusiforme en el tercio distal de la porción descendente, calcificaciones del arco y la porción descendente. Moderada a severa calcificación del plano valvular aórtico. El corazón globalmente aumentado de tamaño. Imagen sugerente de un trombo de aproximadamente 1 cm en la región apical del ventrículo izquierdo. No hay derrame pericárdico. El esófago torácico se observa moderadamente dilatado, existe un engrosamiento con calcificaciones en la unión esófago-gástrica, con un plano adiposo perilesional conservado.
Impresión: Lesión parenquimatosa pulmonar del lóbulo superior izquierdo, que hace plantear como primera posibilidad diagnóstica una lesión neoplásica brocogénica, no se puede descartar una presentación inhabitual de foco neumónico, eventualmenhte controlar. Tromboembolismo pulmonar segmentario del lóbulo inferior derecho. Signos de estenosis de la válvula aórtica. Pequeño trombo del ápex del ventrículo izquierdo.